Informe de TC de tórax

Hallazgos:
Examen técnicamente adecuado, con buena opacificación de la arteria pulmonar y sus ramas principales y segmentarias. No se observan defectos de llene en el árbol arterial pulmonar compatibles con trombos en segmentos arterials evaluables. Tronco de la arteria pulmonar de 23 mm de diámetro. Cámaras cardiacas de tamaño conservado, con relación VD/VI < 1. Grandes vasos mediastínicos sin alteraciones. Ateromatosis aórtica y de vasos supraaórticos. Adenopatía retrotraqueal y paratraqueal inferior derecha de hasta 11 mm. Superficies pleurales y pericardio sin alteraciones. Árbol traqueo-bronquial principal permeable. Focos difusos de vidrio esmerilado y condensaciones de distribución predominantemente periférica y peribroncovascular, en todos los lóbulos. Lesión quística aislada de 10 mm en el segmento anterior del lóbulo superior derecho. Esqueleto torácico sin lesiones de aspecto agresivo.

Impresión:
Examen sin evidencias de tromboembolismo pulmonar. Hallazgos altamente sugerentes de neumonía COVID 19. Adenopatías mediastínicas, inespecíficas. Ateromatosis aórtica y de vasos supraaórticos.